Descripción de hallazgos: Se logra adecuado contraste a nivel de arteria pulmonar y ramas segmentarias. Defectos de llene correspondientes a trombos, a nivel de la bifurcaci´´on de la rama izquierda de la arteria pulmonar, en la rama de la arteria pulmonar para el segmento anterior y apicoposterior del lóbulo superior izquierdo, y en rama subsegmentaria posterior del lóbulo superior derecho. Arteria pulmonar a nivel de la bifurcación de calibre normal, mide 26 mm. Cámaras cardiacas de tamaño normal, sin desviación de septo y con relación VD/VI menor a 1. Árbol tráqueo-bronquial principal permeable. Grandes vasos mediastínicos de trayecto y calibre normales. Bandas atelectásicas lingular, segmentaria basal izquierda y subsegmentaria basal derecha. Leve cantidad de derrame pleural bilateral, mayor a izquierda. No se observa linfonodos mediastínicos aumentados de tamaño.
Impresión diagnóstica: Tromboembolismo pulmonar bilateral. Atelectasias bilaterales. Derrame pleural izquierdo. Nota : Se da aviso telefónico a Servicio de Cirugía.